TC DE TÓRAX
HALLAZGOS: La opacidad visible en radiografía corresponde a calcificación gruesa en la primera articulación condroesternal. Bronquiectasias cilíndricas en ambos pulmones más evidentes en los lóbulos inferiores. No se observa imágenes de condensación. Cuatro nódulos pulmonares de 4 mm o menos ubicados en língula, lobulo inferior izquierdo y segmento superior del lóbulo superior derecho No se observa derrame pleural ni neumotórax. Grandes vasos mediastínicos de trayecto y calibre normales. Corazón de tamaño normal. Linfonodos hiliares levemente aumentados de tamaño. Cuerpos vertebrales T11-T12 con irregularidad de los elementos vertebrales posteriores y material aparentemente quirúrgico intramedular a este nivel. Pequeña imagen nodular hipodensa en el lóbulo tiroideo izquierdo de 3 mm.
IMPRESIÓN: Bronquiectasias cilíndricas bilaterales. Pequeños nódulos pulmonares bilaterales de naturaleza indeterminada. Cambios de aspecto post quirúrgico vertebrales dorsales inferiores.